TC de tórax

Hallazgos:
Vía aérea principal permeable. Bronquiectasias cilíndricas, principalmente en segmento anterior del lóbulo superior derecho, segmento medial del lóbulo medio, língula, segmento basal medial y anterior del lóbulo inferior izquierdo. Extenso vidrio esmerilado bilateral, difuso, de predominio en lóbulos medios, língula y lóbulos inferiores, asociado a pequeñas imágenes nodulares centro lobulillares mal definidas, bilaterales y simétricas, con signos de fibrosis periférica caracterizada por bronquiectasias por tracción. No se observa panalización. Áreas de atenuación en mosaico de perfusión en el lóbulo medio y língula. Corazón de tamaño normal. Pericardio sin alteraciones. Superficies pleurales sin alteraciones. Grandes vasos mediastínicos de calibre y trayecto normales. La aorta ascendente mide 32 mm y la descendente mide 24 mm respectivamente. El tronco de la arteria pulmonar mide 27 mm. Adenopatías paratraqueales derechas, infracarinales, prevasculares y subaórticas de hasta 11 mm. Esqueleto torácico sin alteraciones.

Impresión:
Enfermedad pulmonar difusa compatible con neumonitis por hipersensibilidad con elementos de fibrosis. Adenopatías mediastínicas.